Informe de TC de tórax

Hallazgos:
Masa perihiliar derecha, de realce heterogéneo e imágenes hipodensas centrales y de bordes irregulares que compromete principalmente el segmento posterior del lóbulo superior derecho y lóbulo medio, donde mide aproximadamente 64 x 61 x 34 mm y 68 x 90 x 67 mm respectivamente. La lesión contacta el pericardio y las estructuras broncovasculares hiliares derechas, determinando disminución de calibre de los bronquios segmentarios adyacentes, estenosis y amputación de algunas ramas subsegmentarias de la arteria pulmonar y de las venas pulmonares derechas. Existe engrosamiento septal levemente irregular del pulmón derecho, el cual es más evidente en el lóbulo superior. Se asocia marcado engrosamiento pleural nodular y concéntrico ipsilateral, siendo mayor hacia el aspecto basal anterior y en porción mediastínica, determinando disminución de volumen del campo pulmonar derecho. Derrame pleural derecho moderado loculado, de densidad líquida y con presencia de algunas burbujas aéreas en región apical y posterior del lóbulo superior. Numerosos nódulos pulmonares izquierdos sólidos y sub sólidos de hasta 8 mm, con el de mayor tamaño en língula (imagen 236) Leve derrame pericárdico. Corazón de tamaño normal. Aorta torácica de calibre conservado. Tubo leve cantidad de placas ateromatosas parcialmente calcificadas. Troncos supraaórticos de configuración habitual, permeables. Adenopatías mediastínicas en espacios paratraqueal superior e inferior derecho. Adenopatías hiliares derechas y subcarinales que se confunden con la lesión perihiliar, de hasta 20mm. Aorta torácica de calibre conservado. Ateromatosis parcialmente calcificada aórtica. Calcificaciones en vasos coronarios y plano valvular aórtico. Discontinuidad de la cortical ósea interna de los 3ª, 4ª y 5º arcos costales antero laterales derechos, los cuales se encuentran adyacentes al engrosamiento pleural nodular descrito. Glándula tiroides aumentada de tamaño en forma difusa.

Impresión:
Masa pulmonar derecha de aspecto neoplásico. Engrosamiento pleural concéntrico nodular con derrame loculado, adenopatías mediastínicas e hiliares y lesiones osteolíticas en arcos costales derechos sugerentes de compromiso secundario. Nódulos pulmonares izquierdos de aspecto sospechoso. Engrosamiento septal pulmonar derecho sugerente linfangitis carcinomatosa o congestión linfática. Ateromatosis aortocoronaria. Bocio.